Tomografía computada de tórax
Hallazgos: Árbol traqueo-bronquial principal permeable. Opacidades en vidrio esmerilado y nódulos centrolobulillares parcialmente confluentes en lóbulo medio, y en menor medida, en el segmento superior del lóbulo inferior derecho, asociados a engrosamiento bronquial en las mismas localizaciones y en las porciones basales del lóbulo superior derecho. No se identifican nódulos sospechosos. No se observa engrosamiento ni derrame pleural. Tampoco hay neumotórax. Corazón de tamaño normal. No se observa engrosamiento ni derrame pericárdico. Grandes vasos mediastínicos de trayecto y calibre conservados. No se visualizan adenopatías hiliares ni mediastínicas. Porciones visibles del esqueleto sin lesiones traumáticas ni destructivas.
Impresión diagnóstica: Opacidades en vidrio esmerilado y nódulos centrolobulillares, asociados a engrosamiento bronquial en las localizaciones descritas, que por su distribución pueden corresponder a una infección por micobacteria no tuberculosa.